Hallazgos: Árbol tráqueo-bronquial principal permeable. Grandes vasos mediastínicos de trayecto y calibre normal. Pulmones bien insuflados, sin imágenes de condensación. Persisten nódulos pulmonares bilaterales, en las siguientes ubicaciones y tamaños. Ubicación 18/05/2012 13/11/2012 Segmento basal lateral del LID 6 6 Segmento basal anteromedial del LII 8 8 Segmento superior del LII 6 6 Segmento anterior del LSI 4 5 Los nódulos pequeños adosados a las pleuras permanecen sin cambios significativos respecto a estudio previo. No se observa derrame pleural. Adenopatías hiliares derechas, sin cambios. Corazón de tamaño normal.
Impresión: Nódulos pulmonares bilaterales, de naturaleza indeterminada, sin cambios significativos respecto a examen previo. Adenopatías hiliares derechas de carácter inespecífico.